TC DE TÓRAX
DESCRIPCIÓN DE HALLAZGOS: Vía aérea principal permeable. Enfermedad pulmonar difusa caracterizada por bronquiectasias y bronquiolectasias por tracción y panalización, asociadas a algunas opacidades en vidrio esmerilado, de distribución periférica y de predominio basal, con leve compromiso peribroncovascular en los lóbulos superiores, que ha progresado significativamente respecto a examen previo. Han aparecido focos de condensación en el lóbulo inferior derecho. Algunos lobulillos de menor densidad del parénquima menor calibre de los vasos en el pulmón derecho. Enfisema paraseptal sustancial, ha aumentado el tamaño de los quistes aéreos subpleurales de los lóbulos inferiores. No se observa derrame pleural ni neumotórax. El tronco de la arteria pulmonar mide 30 mm. Calcificaciones parietales aórticas. Corazón de tamaño normal, no se observa derrame pericárdico. Adenopatías cervicales inferiores, mediastínicas e hiliares de hasta 16 mm, de mayor tamaño Muy pequeña hernia hiatal por deslizamiento. Esófago levemente dilatado, con gas en el lumen. Ascenso diafragmático izquierdo. A nivel dorsal inferior se observa algunas imágenes ovaladas con densidad de líquido en relación a los neuroforámenes, la de mayor tamaño a izquierda de aproximadamente 24 mm en el nivel T10. Sin lesiones óseas de carácter destructivo. Pequeñas lesiones focales hipodensas de aspecto quístico.
IMPRESIÓN DIAGNÓSTICA: Enfisema pulmonar y enfermedad pulmonar difusa fibrosa con patrón compatible con UIP, con significativa progresión. Focos de condensación en el lóbulo inferior derecho, que pueden corresponder a neumonía. Adenopatías cervicales inferiores, hiliares y mediastínicas. Ateromatosis aórtica. Nódulos neuroforaminales dorsales inferiores, pueden corresponder a tumores de vaina neural.